TC de tórax

Descripción de hallazgos:
Se logra adecuado contraste a nivel de arteria pulmonar y ramas segmentarias. No se observan defectos de llene sugerentes de trombos. Arteria pulmonar a nivel de la bifurcación de calibre normal mide 28 mm. Cámaras cardiacas de tamaño normal, sin desviación de septo y con relación VD/VI menor a 1. Árbol tráqueo-bronquial principal permeable. Pulmones bien insuflados, sin imágenes de condensación. Nódulo de 5 mm en el lóbulo inferior derecho (imagen 156). Tenue vidrio esmerilado bibasal que impresiona estar en el contexto de hipoventilación. Grandes vasos mediastínicos de trayecto y calibre normal No se observa derrame pleural. No se observa linfonodos mediastínicos aumentados de tamaño. Lóbulo tiroideo izquierdo aumentado de tamaño a expensas de un nódulo heterogéneo de 26 mm, parcialmente definido. Esteatosis hepática difusa y hepatomegalia.

Impresión:
Examen negativo para tromboembolismo pulmonar. Pequeño nódulo pulmonar derecho naturaleza indeterminada. Nódulo tiroideo izquierdo.